TOMOGRAFÍA COMPUTADA DE TÓRAX

HALLAZGOS:
Árbol traqueo-bronquial principal permeable. Banda atelectásica basal izquierda. Pequeño nódulo en vidrio esmerilado, de 5mm en el segmento apical del lóbulo superior derecho. Nódulos pulmonares de 4mm en el segmento posterior del LSD y del LSI y en el basal anterior del LID, todos de aspecto indeterminado. Mínimo enfisema centrolobulillar y paraseptal. Leve derrame pleural izquierdo. No se observa derrame pericárdico. Corazón de tamaño normal. Grandes vasos mediastínicos de trayecto y calibre normales. Ateromatosis cálcica aórtica. Linfonodo pre traqueal y subcarinal aumentado de tamaño, mide hasta 10mm en el diámetro menor. Linfonodos paraesofágicos derechos aumentados de tamaño.

IMPRESIÓN:
Atelectasia basal izquierda. Nódulos pulmonares de aspecto indeterminado. Mínimo enfisema centrolobulillar y paraseptal. Leve derrame pleural izquierdo. Linfoadenopatías mediastínicas inespecíficas. Ateromatosis cálcica aórtica.